Descripción de hallazgos: Árbol tráqueo-bronquial principal permeable. Grandes vasos mediastínicos de trayecto y calibre normal. Las zonas de atenuación en vidrio esmerilado han aumentado respecto a TC previa. Pequeños nódulos pulmonares bilaterales sin cambios respecto a examen previo. Se ha agregado derrame pleural bilateral leve. No se observa linfonodos mediastínicos aumentados de tamaño. Corazón aumentado de tamaño. Ateromatosis aórtica y de arterias coronarias. Vía venosa yugular izquierda con extremo distal en aurícula derecha. Sonda enteral con extremo distal en estómago.
Impresión: Enfermedad pulmonar intersticial difusa con evidencia de aumento del compromiso pulmonar al comparar con examen previo. Ateromatosis aórtica y de arterias coronarias. Cardiomegalia.